INFORME DE TC DE TÓRAX

HALLAZGOS:
Vía aérea principal permeable. No se observa focos de condensación. Pequeños nódulos de 2 mm paracisural derecho y en segmento anterior del lóbulo superior izquierdo. No se observa derrame pleural. Grandes vasos mediastínicos de trayecto y calibre conservados. Corazón de tamaño normal. Calcificaciones en arterias coronarias. Linfonodos mediastínicos de tamaño normal. Esqueleto óseo torácico sin lesiones destructivas.

IMPRESIÓN:
Pequeños nódulos pulmonares bilaterales de naturaleza indeterminada. Ateromatosis cálcica de arterias coronarias.